Informe de TC de tórax

Hallazgos:
Enfermedad severa de tres vasos, estudio prequirúrgico revascularización miocárdica. Hallazgos. Vía aérea principal permeable, con engrosamiento difuso de las paredes bronquiales, especialmente en las bases pulmonares. No se observa focos de condensación ni nódulos de morfología sospechosa. Tampoco derrame pleural. Tiroides levemente aumentada de tamaño. Grandes vasos mediastínicos de calibre normal. Algunas calcificaciones parietales finas en la raíz aórtica y en aorta descendente, no se observa calcificaciones en la aorta ascendente tubular. Corazón de tamaño normal. Calcificaciones coronarias. No se observa derrame pericárdico. Tampoco se identificaron adenopatías según criterio de tamaño. Sin lesiones óseas de carácter agresivo. Secuela de fractura del quinto arco costal lateral derecho. Distancia mínima entre la tabla interna del esternón y el pericardio de 20 mm, medido a nivel del cuerpo distal.

Impresión:
Ateromatosis aortocoronaria.